Descripción de hallazgos: Árbol tráqueo bronquial principal permeable. No se observa focos de condensación. En el segmento apical del lóbulo superior derecho se observa un pequeño nódulo sólido de 3 mm. (imagen 70). No observo derrame pleural. Corazón de tamaño normal. No se observa derrame pericárdico. Grandes vasos mediastínicos de calibre y trayecto conservado. No se observa linfonodos mediastínicos aumentados de tamaño. Esqueleto torácico sin lesiones infiltrativas ni traumáticas evidentes. Gran masa renal izquierda de aspecto neoplásico, compatible con diagnóstico de referencia.
Impresión: Pequeño nódulo pulmonar derecho, de naturaleza indeterminada.